Hallazgos:
Examen técnicamente adecuado, con buena opacificación de la arteria pulmonar y sus ramas. El examen muestra un defecto de llene en la rama izquierda de la arteria pulmonar previo a su división y que se extiende hacia las ramas segmentarias del pulmón izquierdo, con excepción de la rama para el segmento superior del lóbulo inferior, identificando algunos trombos de ubicación central. También se identifican defectos de llene, algunos ubicación central, en las ramas segmentarias de la arteria pulmonar para el lóbulo superior derecho y para los segmentos basales posterior y lateral derechos. Tronco de la arteria pulmonar de 26 mm de diámetro. Cámaras cardiacas de tamaño conservado, con relación VD/VI < 1. Pequeña cantidad de líquido pericárdico. Grandes vasos mediastínicos de trayecto y calibre conservados. No se observan linfonodos mediastínicos aumentados de tamaño. Superficies pleurales sin alteraciones. Tráquea y bronquios principales permeables. Pulmones sin imágenes de condensación ni nódulos sospechosos. Esqueleto torácico sin lesiones destructivas o infiltrativas evidentes. Cambios degenerativos en columna dorsal.

Impresión diagnóstica:
Tromboembolismo pulmonar de aspecto reciente según lo descrito, sin signos de sobrecarga derecha.